Informe de TC de tórax
Hallazgos: Árbol tráqueo-bronquial principal permeable. Grandes vasos mediastínicos de trayecto y calibre normal, permeables. La aorta ascendente mide 34 mm, la arteria pulmonar 33 mm y aorta descendente 26 mm. Calcificaciones parietales de aorta torácica, troncos supraaórticos y del anillo de la válvula mitral. Estenosis de la arteria subclavia izquierda Pulmones bien insuflados, bronquiectasias aislada en lobulo superior izquierdo. Pequeños nódulos pulmonares bilaterales en las siguientes ubicaciones - Segmento anterior del LSD: dos nódulos de 3 mm. - Posterior del LSD: 3 mm. - Anterior del LSI: 3 mm (calcificado) No se observa derrame pleural. No se observa linfonodos mediastínicos aumentados de tamaño. Corazón de tamaño normal. Ascenso del hemidiafragma izquierdo
Impresión diagnóstica: Nódulos pulmonares de naturaleza indeterminada. Calcificaciones parietales de aorta torácica y troncos supraaórticos. Estenosis de la arteria subclavia izquierda.